TC de tórax
Hallazgos: Se logra adecuado contraste a nivel de arteria pulmonar y ramas segmentarias. No se observan defectos de llene sugerentes de trombos. Tronco de la arteria pulmonar de calibre normal, mide 24 mm a nivel de la bifurcación. Grandes vasos mediastínicos de trayecto y calibre normal. Cámaras cardiacas de tamaño normal, sin desviación de septo y con relación VD/VI menor a 1. Árbol tráqueo-bronquial principal permeable. Opacidades en vidrio esmerilado bilaterales, parcheadas, de predominio periférico y basal, con algunos focos de condensación bibasales. No se observan nódulos sospechosos. Superficies pleurales y pericardio sin alteraciones. No se observa derrame pleural. Adenopatías subcarinales, subaórticas e hiliares derechas, hasta 11 mm. Cuerpo óseo corticado adyacente a la apófisis espinosa T1. Hígado de morfología normal, con disminución difusa de su densidad.
Impresión: Examen sin evidencia de tromboembolismo pulmonar. Hallazgos altamente sospechosos de neumonía por COVID. Esteatosis hepática difusa.